Informe de TC de tórax

Hallazgos:
Adecuada opacificación de la arteria pulmonar y sus ramas principales, no identificando defectos de llene categóricos en el árbol arterial pulmonar compatibles con tromboembolismo. Disminución gradual de la representación de la vasculatura arterial pulmonar hacia las ramas subsegmentarias basales posterior y lateral a derecha, que impresionan más bien corresponder a fenómenos de flujo. Dilatación leve del VD. Restantes cámaras cardíacas de tamaño conservado. Tronco de la arteria pulmonar de calibre normal, mide 27 mm. Aorta torácica de calibre normal, permeable. Arteria bronquial derecha que nace desde el arco aórtico, levemente dilatada, mide 2,5 mm. Cánula de traqueostomía bien posicionada. Secreciones por sobre el balón de la cánula traqueal. Vía aérea central principal permeable. Han aumentado las opacidades difusas en vidrio esmerilado bilaterales con cierto predominio central, lo cual es más evidente en lóbulos superiores, medio e inferiores. También han aumentado en extensión las condensaciones basales periféricas. Aumento en número y tamaño de las lesiones quísticas pulmonares del lóbulo medio. El quiste de mayor tamaño del lóbulo superior derecho mantiene estable. Ya no es visible el nódulo cavitado basal posterior izquierdo, donde actualmente se aprecia un foco de condensación. No se observa derrame pleural ni pericárdico. Prácticamente se ha resuelto el neumomediastino. Adenopatías paratraqueal derecha y subcarinal de hasta 12 mm. Adenopatía hiliar derecha de 10 mm. Catéter venoso central derecho con extremo distal en vena cava superior. Resto del estudio sin nuevos hallazgos.

Impresión:
Examen negativo para tromboembolismo pulmonar. Progresión de los focos de condensación y en vidrio esmerilado bilaterales. Aumento en número y tamaño de las lesiones quísticas en el lóbulo medio. Considerar dentro de las posibilidades pneumocystis jirovecii. Resolución del neumomediastino.